Tomografía computada de tórax

Hallazgos:
Corazón y grandes vasos mediastínicos de calibre y trayecto normal. vía venosa yugular derecha con extremo distal en vena cava superior. Múltiples adenopatías supraclaviculares, axilares bilaterales, y en compartimentos mediastínicos paratraqueal, prevascular, adenopatía epipericárdica derecha. Moderado derrame pleural derecho sin evidencia de encapsulamiento, y con densidad en rango de los líquidos. En imágenes de abdomen superior se observa esplenomegalia, signos de daño hepático y ascitis. Tráquea y grandes bronquios permeables, parénquima pulmonar parcialmente insuflado, presentando atelectasia pasiva con bronquios permeables del lóbulo inferior derecho. Engrosamiento liso bilateral de los septos interlobulillares. Derrame pleural izquierdo laminar.

Impresión:
Moderado derrame pleural derecho, mínimo derrame pleural izquierdo. Poliadenopatías mediastínicas, axilares y supraclaviculares. Signos de edema pulmonar intersticial. Signos de daño hepático crónico e hipertensión portal.